Tomografía computada de tórax

Descripción de hallazgos:
Árbol traqueo-bronquial principal permeable. No se identifica imágenes de condensación. La pequeña opacidad peribronquiolar del segmento superior de lóbulo inferior izquierdo (imagen 154) conocida persiste sin cambios. Trazas de enfisema pulmonar. Superficies pleurales y pericardio sin alteraciones. Corazón de tamaño normal. Grandes vasos mediastínicos de calibre y trayecto conservado. Ateromatosis parcialmente calcificada del arco aórtico, de origen de los vasos supraaórticos y de la aorta descendente. No se identifica linfonodos mediastínicos aumentados de tamaño. Esqueleto torácico sin lesiones óseas traumáticas ni destructivas evidentes. Espondilosis dorsal multisegmentaria. Reservorio de quimioterapia yugular derecho con extremo distal insinuado en aurícula derecha. Pequeños nódulos tiroideos hipodensos. Calcificación puntiforme en el plano dermo-epidérmico de la región mamaria derecha.

Impresión:
Examen sin evidencia de metástasis de primario conocido. Enfisema pulmonar mínimo. Ateromatosis aórtica.